TC de tórax
Hallazgos: Se obtuvo buena representación del tronco y las ramas de la arteria pulmonar. No se observan defectos de llenado sugerentes de trombos. Calibre del tronco de la arteria pulmonar alcanza 2,9 cm. La relación entre el diámetro del ventrículo derecho y el ventrículo izquierdo es menor a 1. No se observa derrame pericárdico. Escaso derrame pleural bibasal asociado a pequeño foco de condensación basal izquierdo y pequeñas bandas atelectásicas ipsilaterales. El calibre de las arterias bronquiales se encuentra dentro de lo normal.
Impresión diagnóstica: Examen negativo para TEP. Foco de condensación basal izquierdo con bandas atelectásicas pequeñas.